TOMOGRAFÍA COMPUTADA DE TÓRAX
DESCRIPCIÓN DE HALLAZGOS: Árbol traqueo-bronquial principal permeable. Pulmones adecuadamente insuflados, sin imágenes de condensación ni nódulos. Superficies pleurales y pericardio sin alteraciones. Corazón de tamaño normal. Grandes vasos mediastínicos de trayecto y calibre normales. No se observan linfonodos mediastínicos aumentados de tamaño. Fracturas lineales, no desplazadas del 5° y 11° arco costal posterior izquierdo, 8º aspecto lateral costal izquierdo y 6º costal derecha en su aspecto lateral levemente desplazada y con aumento de volumen de las partes blandas adyacentes.
IMPRESIÓN DIAGNÓSTICA: Fracturas del 5°, 8º y 11° arcos costales izquierdos y 6º arco costal derecho.